TOMOGRAFÍA COMPUTADA DE TÓRAX

HALLAZGOS:
Árbol traqueo bronquial principal permeable. Pulmones sin imágenes de condensación. Nódulos de 7 mm y de 4 mm en el segmento ápico - posterior (imagenes 38 y 79) del lóbulo superior izquierdo. Densidades nodulares en los lóbulos superiores y en lóbulo inferior derecho, especialmente subpleurales Nódulo calcificado de 4 mm en el segmento medial del lóbulo medio, benigno. Engrosamientos pleurales bilaterales, uno de ellos calcificados en la región apical derecha. No se observa derrame pleural. Pericardio sin alteraciones. Corazón de tamaño normal. Aorta con calcificaciones parietales. Aumento de calibre de la aorta ascendente hasta 41 mm. Linfonodos mediastínicos de tamaño normal, a nivel subcarinal calcificados. Linfonodos hiliares de hasta 8 mm. Pectus excavatum.

IMPRESIÓN:
Los hallazgos descritos son sugerentes de neumoconiosis (silicosis). Correlacionar con antecedentes de exposición. Dilatación de aorta ascendente. Ateromatosis cálcica aórtica. Pectus excavatum.